HALLAZGOS:
Vía aérea central permeable, de calibre normal. Pulmones bien expandidos, sin foco de condensación. Opacidad hipo ventilatoria basal posterior bilateral, que se revierte al adquirir en prono. Corazón y grandes vasos mediastino de calibre y trayecto normal, no observo derrames pleural ni pericárdico. No se evidencia adenopatías mediastínicas.

IMPRESIÓN:
Sin hallazgos de significado patológico.